Tomografía computada de tórax

Hallazgos:
Árbol traqueo-bronquial principal permeable. Pulmones adecuadamente insuflados, sin imágenes de condensación ni nódulos. Enfisema centrolobulillar y paraseptal de predominio apical, de leve a moderada cuantía. Escasas densidades reticulares periféricas inespecificas sin bronquiolectasias por tracción ni imágenes de panalización que sugieran desarrollo de fibrosis. Superficies pleurales y pericardio sin alteraciones. Corazón de tamaño normal. Grandes vasos mediastínicos de trayecto y calibre normales. El tronco de la arteria pulmonar mide 26mm. Escasas placas aorticas calcificadas que predominan en porción anterior del arco aórtico y mínimas calcificaciones parietales coronarias No se observan linfonodos mediastínicos aumentados de tamaño. Esqueleto torácico sin lesiones.

Impresión diagnóstica:
Enfisema pulmonar. Sin evidencias categóricas de enfermedad pulmonar difusa. Ateromatosis aorto-coronaria